Hallazgos:
Arbol traqueobronquial principal permeable. Pequeño traqueocele póstero-lateral derecho. Vasos mediastínicos de trayecto y calibre conservados. No se observan signos de neumotórax ni derrame pleural. Pulmones adecuadamente insuflados. Se observan varios nódulos calcificados que predominan en los lóbulos superiores. Nódulo sólido el mayor de 6 mm en el segmento lateral del lóbulo medio, sin variaciones respecto a exámenes previos, sin cambios significativos desde examen disponible del año 2007. Se observan algunos nódulos centrolobulillares de distribución periférica en los segmentos anteriores de ambos lóbulos superiores y en ambas bases pulmonares. Linfonodos pretraqueales menores a 10 mm, y linfonodos hiliares calcificados derechos. Corazón de tamaño normal. Sin signos de derrame pericárdico.

Impresión diagnóstica:
Nódulos pulmonares de naturaleza indeterminada, sin cambios significativos respecto a exámenes previos. Nódulos calcificados de aspecto benigno.